TOMOGRAFÍA COMPUTADA DE TÓRAX
HALLAZGOS: Árbol traqueo-bronquial principal permeable. Pulmones adecuadamente insuflados, sin imágenes de condensación. Nódulo pulmonar sólido de 10 mm en el segmento anterior del lóbulo superior izquierdo. Nódulos centrolobulillares en vidrio esmerilado mal definidos, de predominio en los lóbulos superiores y medio. Fina banda atelectásica basal posterior derecha. No se identifica derrame pleural. Corazón de tamaño conservado. Ateromatosis de arterias coronarias. Aumento de calibre del tronco de la arteria pulmonar, mide 35 mm. Aorta con escasas calcificaciones parietales. Como variante anatómica se identifica arteria subclavia aberrante derecha. No se observan linfonodos mediastínicos aumentados de tamaño. Alambres de esternotomía bien alineados e indemnes. Cambios degenerativos en columna dorsolumbar.
IMPRESIÓN: Nódulo sólido en el lóbulo superior izquierdo, sin cambios. Signos de hipertensión pulmonar. Ateromatosis aorto-coronaria.